Tomografía computada de tórax

Hallazgos:
Árbol tráqueo bronquial principal permeable. Pulmones hipoinsuflados. Focos de consolidación de asociado a vidrio esmerilado en LSD, y LII, no se demostró lesiones pulmonares cavitarias. Nódulo periférico en LII, de 7 mm (imagen 105). Leve engrosamiento pleural asociado a una calcificación lineal en la región posterior derecha. Pericardio sin alteraciones. Corazón de tamaño aumentado. Grandes vasos mediastínicos de trayecto conservado. Placas de ateroma calcificado peri-aórtica. Tronco de la arteria pulmonar mide 31 mm. Adenopatías paratraqueales derechas, subcarinal, y ambos hilios pulmonares mayor a izquierda , no confluentes y que miden hasta 13 mm. No se observan lesiones óseas traumáticas ni destructivas en el esqueleto torácico.

Impresión diagnóstica:
Patrón de relleno alveolar multifocal asociado a adenopatías hiliares y mediastínicas, el diagnóstico diferencial incluye neumonía, hemorragia alveolar, entre otras posibilidades. Cardiomegalia. Signos de hipertensión pulmonar. Ateromatosis aórtica. Nódulo pulmonar indeterminado.